TC DE TÓRAX

HALLAZGOS:
Árbol traqueo-bronquial principal permeable. Sin imágenes de condensación. Los pequeños nódulos pulmonares descritos en estudio anterior no presentan variaciones, el mayor de ellos se ubica en el lóbulo inferior izquierdo, mide 4 mm (imagen 185), No han aparecido nuevos nódulos pulmonares. Superficies pleurales y pericardio sin alteraciones. Corazón de tamaño normal. Grandes vasos mediastínicos de trayecto y calibre normales. No se observa adenopatías mediastínicas. Esqueleto torácico sin lesiones destructivas ni infiltrativas evidentes.

IMPRESIÓN:
Nódulos pulmonares bilaterales sin cambios al comparar con estudio de mayo de 2017.